HALLAZGOS: Árbol traqueobronquial principal permeable. Disminución de volumen del ápice derecho y del lóbulo medio, asociado a opacidades reticulares periféricas y bronquiectasias por tracción compatible con cambios post actínicos. Retículo cortical en el aspecto anterior de ambos lóbulos inferiores y língula, en esta última con bronquiolectasias por tracción aisladas, asociado a algunas imágenes quísticas en el segmento basal posterior del lóbulo inferior derecho, sin cambios significativos respecto estudio previo. Moderados enfisema centroacinar, de predominio hacia los lóbulos superiores. Múltiples nódulos calcificados en ambos campos pulmonares, sugerentes de granulomas, sin significado patológico actual. No han aparecido nódulos sospechosos. Placas y nódulos pleurales calcificados tanto parietales como mediastínicos, sin cambios respecto estudio previo. No se observa derrame pleural. Leve cardiomegalia, a expensas de las cavidades auriculares. No se observa derrame pericárdico. Marcada ateromatosis de las arterias coronarias. Tronco de la arteria pulmonar de calibre normal, con dilatación de la rama derecha de hasta 28 mm. Aorta de trayecto elongado y con marcada ateromatosis cálcica. El resto de los grandes vasos mediastínicos de trayecto calibre normales. Múltiples linfonodos calcificados mediastínicos e hiliares. Signos de mastectomía derecha, con algunas calcificaciones amorfas en el espesor de la pared torácica este nivel con algunas retracciones. No se observan lesiones óseas traumáticas ni destructivas. Cambios degenerativos multisegmentarios de la columna cervical baja y dorsal.
IMPRESIÓN: Examen sin hallazgos sugerentes diseminación en el tórax. Cambios post actínicos periféricos derechos. Placas pleurales bilaterales con aspecto de una enfermedad pleural relacionada al asbesto. Enfisema pulmonar. Ateromatosis aortocoronaria.